TC de tórax
Hallazgos: Árbol traqueo-bronquial principal permeable, con disminución del diámetro transverso de la tráquea desde su ingreso al tórax hasta la carina. Pulmones adecuadamente insuflados, sin imágenes de condensación. Presenta múltiples nódulos en el lóbulo derecho (imágenes: 51, 74, 92, 110, 113,119, 182, 189) e izquierdo (imágnes: 147, 152, 164, 201), de hasta 5 mm. Asimismo se observa enfisema subpleural y centrolobulillar de predominio en lóbulos superiores. Superficies pleurales y pericardio sin alteraciones. Corazón de tamaño normal. Grandes vasos mediastínicos de trayecto y calibre normales. Ateromatosis en el nacimiento de las arterias coronarias. No se observan linfonodos mediastínicos aumentados de tamaño. Lóbulo tiroideo izquierdo aumentado de tamaño con extensión intratorácica, mide 65 mm de longitud céfalo-caudal. Esqueleto torácico sin lesiones traumáticas ni infiltrativas evidentes, con espondilosis dorsal. Imágenes hipodensas y otras isodensas adyacentes a ambos riñones, que pudiesen corresponder a quistes.
Impresión: Enfisema pulmonar. Múltiples nódulos pulmonares de hasta 5 mm, de aspecto inespecífico. Bocio intratorácico. Tráquea en sable. Ateromatosis de arterias coronarias.